Hallazgos:
Árbol tráqueo-bronquial principal permeable. Pequeño traqueocele cervical posterior sin cambios. Grandes vasos mediastínicos de trayecto y calibre normal. Pulmones bien insuflados, sin imágenes de condensación ni nódulos. Se observan múltiples quistes de pared fina no mayores de 13 mm, de distribución difusa. No presenta variaciones significativas con respecto a examen previo (aunque no son absolutamente comparables por el uso de distinto grosor de corte). No se observa derrame pleural. No se observa linfonodos mediastínicos aumentados de tamaño. Corazón de tamaño normal.

Impresión:
Control linfangioleiomiomatosis, sin cambios significativos